Tomografía computada de tórax

Hallazgos:
Catéter yugular izquierdo con extremo insinuado en aurícula derecha. Venas subclavias y axilares permeables. Árbol traqueo-bronquial principal permeable. Pulmones adecuadamente insuflados, con focos de condensación bibasales, asociados a mínimo derrame pleural bilateral. Corazón de tamaño normal. Grandes vasos mediastínicos de trayecto y calibre normales. Linfoadenopatías paraórticas, infraclavicular izquierdo y axilares bilaterales, algunas con centro hipodenso, que miden hasta 31 mm.

Impresión diagnóstica:
Derrame pleural bilateral asociados a focos de condensación bibasales. Adenopatías paraórticas, infraclavicular izquierdo y axilares bilaterales algunas con signos de necrosis central.